TC de tórax

Hallazgos:
Arbol tráqueo bronquial principal permeable. Parénquima pulmonar con patrón reticular y en vidrio esmerilado, de predominio basal y periférico asociados a bronquiectasias por tracción y panalización, con gradiente ápico basal. No se observan focos de condensación ni nódulo pulmonares mayores a 3 mm. El tronco de la arteria pulmonar mide 31 mm, la aorta ascendente 42 mm y la descendente 33 mm. Calcificaciones parietales aórticas y coronarias. Corazón aumentado de tamaño. Leve derrame pericardico. Adenopatías paratraqueales y subcarinales de hasta 13 mm. Cambios degenerativos en columna dorsal.

Impresión:
Enfermedad pulmonar difusa con signos de fibrosis, de patrón consistente con UIP Dilatación del tronco de arteria pulmonar, aorta ascendente y descendente. Calcificaciones parietales aórticas y coronarias. Leve derrame pericardico. Adenopatías paratraqueales y subcarinales. Cambios degenerativos en columna dorsal.